TC DE TÓRAX

HALLAZGOS:
Adecuado contraste de la arteria pulmonar y sus ramas, no se observa defectos de llene sugerentes de trombos. Tronco de la arteria pulmonar de calibre normal. Corazón de tamaño normal. Calcificaciones en arterias coronarias y en el anillo mitral. Aorta torácica de calibre normal, con calcificaciones parietales. No se observa derrame pleural ni pericárdico, tampoco adenopatías. Linfonodos calcificados hiliares derechos. Nódulo tiroideo izquierdo isodenso de 19 mm. Vía aérea principal permeable. No se observa focos de condensación. Nódulo pulmonar periférico en contacto con la cisura en el segmento posterior del lóbulo superior derecho, de 12 mm. Pequeños nódulos de 4 mm en el segmento lateral del lóbulo medio y basal lateral del lóbulo inferior izquierdo. Sin lesiones óseas de carácter destructivo.

IMPRESIÓN:
Sin evidencias de tromboembolismo pulmonar. Nódulos pulmonares bilaterales de naturaleza indeterminada, con nódulo de mayor tamaño en el lóbulo superior derecho. Ateromatosis aortocoronaria. Nódulo tiroideo izquierdo.